Descripción de hallazgos:
Árbol traqueo-bronquial principal permeable. No se observan focos de condensación ni nódulos pulmonares. Enfisema centrolobulillar en lóbulos superiores y pequeña bula en el lóbulo inferior derecho. Densidades lineales irregulares aspecto residual en ambos lóbulos inferiores Superficies pleurales y pericardio sin alteraciones. Corazón de tamaño normal. Grandes vasos mediastínicos de trayecto y calibre normales. Arterias bronquiales de calibre normal. Leve ateromatosis aórtica. No se observan linfonodos mediastínicos aumentados de tamaño. Esqueleto torácico sin lesiones traumáticas ni infiltrativas evidentes.

Impresión:
Enfisema leve. Ateromatosis aórtica leve.